TOMOGRAFÍA COMPUTADA DE TÓRAX

ANTECEDENTES:
Dolor torácico.

HALLAZGOS:
Vía aérea permeable. No se observan focos de condensación o nódulos mayores de 5 mm. Superficies pleurales normales. Aorta de trayecto y calibre conservado. Arteria pulmonar de calibre normal. Corazón normal. Linfonodos hiliares y mediastínicos sin alteraciones. Estructura ósea sin lesiones destructivas o infiltrativas. En las partes blandas de la pared torácica no se observan procesos expansivos o colecciones.

IMPRESIÓN:
Examen sin hallazgos patológicos.